Tomografía computada de tórax

Antecedentes:
Daño hepático crónico. HCC tratado. Control de tto.

Hallazgos:
Tráquea y bronquios principales permeables. Grandes vasos mediastínicos de trayecto y calibre normales. Escasas placas calcificadas en las paredes aórticas. Pequeños nódulos pulmonares calcificados de aspecto benigno.No se observan nódulos pulmonares sospechosos. Trazas de enfisema centrolobulillar.. Corazón de tamaño normal. Pericardio fino. Nódulo paravertebral izquierdo de 14 mm de diámetro a la altura de la tercera vértebra dorsal. Ascitis leve. Signos de daño hepático crónico. Esplenomegalia.

Impresión:
Sin evidencia de diseminación intratorácica de su enfermedad de base. Trazas de enfisema centrolobulillar. Ateromatosis aórtica leve. Pequeño nódulo paravertebral izquierdo compatible con tumor neurogénico.